TOMOGRAFÍA COMPUTADA DE TÓRAX

HALLAZGOS:
Árbol tráqueo-bronquial principal permeable. Grandes vasos mediastínicos de trayecto y calibre normal. Pulmones bien insuflados, sin sombras de condensación ni nódulos. Banda cicatricial basal izquierda. No se observa derrame pleural. No se observa linfonodos mediastínicos aumentados de tamaño. Camaras cardíacas de tamaño normal. Vesícula biliar distendida, con imagen densa en su interior.

IMPRESIÓN DIAGNÓSTICA:
Sin hallazgos patológicos torácicos. Imagen densa en el lumen de la vesicula biliar que se sugiere estudiar con ecotomografia.